Informe de TC de tórax
Descripción de hallazgos: Tráquea permeable. Ocupación parcial del lumen del bronquio intermediario por contenido hipodenso sugerente de secreciones, especialmente en su aspecto anterior, asociado a leve engrosamiento de las paredes bronquiales del LSD y LM y ocupación del lumen de sus porciones distales. Pequeño foco de relleno alveolar periférico en el segmento medial del LM, asociado a atelectasia de dicho segmento y algunas densidades centrolobulillares mal definidas en el LM y LSD. No se observa nódulos pulmonares sospechosos. Pleuras y pericardio normales. Corazón de tamaño normal. Grandes vasos mediastínicos de calibre y trayecto conservado. El tronco de la arteria pulmonar mide 29 mm. de diámetro. Linfonodos mediastínicos e hiliares con diámetro menor a los 10 mm. en su eje menor. Algunos linfonodos paratraqueales se encuentran calcificados. Esqueleto torácico sin lesiones infiltrativas ni traumáticas evidentes.
Impresión diagnóstica: Los hallazgos pulmonares en lóbulo medio y lóbulo superior derecho son sugerentes de etiología inflamatoria infecciosa.